Informe de TC de tórax

Antecedentes clínicos de tumor maligno de colon. Se dispone de tomografía computada del 21 de septiembre del 2017 para comparar. Hallazgos. Tráquea y bronquios de calibre normal, permeables. No se han agregado lesiones nodulares pulmonares ni áreas de condensación. Imagen nodular retráctil pleuropulmonar apical derecha, sin cambios, posiblemente secuelar.. No se ha agregado derrame pleural. Corazón de tamaño normal. Arteria pulmonar y aorta de calibre conservado. No se han agregado adenopatías en mediastino. No se han agregado lesiones óseas destructivas. Pectus excavatum, con índice de Haller de 2,9, medido a nivel de la apófisis xifoides. Muy pequeños nódulos hipodensos tiroideos bilaterales.

Impresión:
Examen sin evidencias de diseminación al tórax. Resto sin cambios significativos.